Hallazgos:
Árbol tráqueo-bronquial principal permeable. Grandes vasos mediastínicos de trayecto y calibre normal. Pulmones bien insuflados, sin nódulos. Áreas de vidrio esmerilado y reticulo intralobulillar, asociado a bronquiectasias y bronquiolectasias por tracción, periféricas, de predominio basal, bilaterales, con tenue respeto subpleural, presente en examen previo. No se observa derrame pleural. No se observa linfonodos mediastínicos aumentados de tamaño. Corazón de tamaño normal. Pequeña hernia hiatal sin cambios respecto a examen previo.

Impresión diagnóstica:
Enfermedad pulmonar intersticial compatible con NSIP, sin cambios respecto a examen previo.